TC de tórax
Hallazgos: Árbol tráqueo-bronquial principal permeable. Grandes vasos mediastínicos de trayecto y calibre normal. Placa de ateroma calcificada en origen de la arteria subclavia izquierda. Pulmones sin imágenes de condensación ni nódulos mayores de 3 mm. Opacidades lineales reticulares finas de predominio basal y periférico, con algunas bronquioloectasias por tracción y vidrio esmerilado con leve acentuación al comparar con estudio previo. No se observa panalización, focos de condensación, nódulos o signos de atrapamiento aéreo. No se observa derrame pleural. No se observan linfonodos mediastínicos aumentados de tamaño. Corazón de tamaño normal.
Impresión diagnóstica: Enfermedad pulmonar difusa con algunos elementos de fibrosis, con signos de leve progresión al comparar con estudio anterior. Ateromatosis en tronco supraaórtico.